TC de tórax

Hallazgos:
Árbol traqueo bronquial principal permeable. No se observan focos de condensación. Nódulo sólido de 3 mm en el segmento anterior de lóbulo superior derecho (imagen 132). Nódulo sólido 4 mm en el segmento basal medial de lóbulo inferior derecho (imagen 239) y otro nódulo sólido de 4 mm en segmento lateral del lóbulo medio (imagen 213). Nódulo de 6 mm adyacente a la cisura mayor y poligonal en el segmento apicoposterior de lóbulo superior izquierdo (imagen 58) y otro nódulo de 4 mm de aspecto poligonal en segmento posterior de lóbulo superior derecho, sugerentes de linfonodos intrapulmonares. Ascenso hemidiafragma izquierdo y atelectasia pasiva adyacente. Algunos bronquios dilatados en los segmentos basales de lóbulos inferiores. Área focal de fibrosis en el lóbulo inferior derecho. Superficies pleurales y pericardio sin alteraciones. Corazón de tamaño normal. Ateromatosis coronaria. Grandes vasos mediastínicos de calibre conservado. Placas ateromatosas calcificadas aórticas. No se observan linfonodos mediastínicos mayores de 10 mm. En el esqueleto torácico no se observan lesiones traumáticas ni destructivas. Quistes de aspecto simple bilaterales de hasta 20 mm a derecha y un nódulo exofítico de 10 mm de contenido denso en el riñón derecho, indeterminado.

Impresión:
Pequeños nódulos pulmonares inespecíficos. Leve dilatación bronquial cilíndrica bibasal. Nodulo exofítico con contenido denso en el riñón derecho, indeterminado.